Informe de TC de tórax

Hallazgos:
Árbol tráqueo bronquial principal permeable. Bronquiectasias y bronquiolectasias quísticas aisladas en el segmento apical del lóbulo superior derecho No se observa imágenes de condensación ni nódulos de carácter sospechoso. Superficies pleurales y pericardio sin alteraciones. Corazón de tamaño normal. Grandes vasos mediastínicos de trayecto y calibre normales. En particular, no hay dilataciones anormales en la aorta ni en los vasos arteriales pulmonares. Tronco de la arteria pulmonar de 25 mm de diámetro. No se observa defectos de llene en el árbol arterial pulmonar sugerentes de tromboembolismo pulmonar. Algunas placas de ateroma calcificadas parietales aórticas y en tronco arterial braquiocefálico. No se observa linfonodos mediastínicos de tamaño aumentado. Esqueleto torácico sin lesiones destructivas evidentes. Pequeñas calcificaciones mamarias izquierdas.

Impresión diagnóstica:
Bronquiectasias en el lóbulo superior derecho. Ateromatosis aórtica.